Tomografía computada de tórax
Hallazgos: Tráquea y bronquios principales permeables. No se observan focos de condensación. Pequeños nódulos pulmonares derechos, sin cambios con respecto a estudios previos. Pequeñas bulas en el vértice ambos lóbulos superiores, sin cambios. No se observa derrame pleural. Corazón de tamaño normal. Pericardio sin alteraciones. Grandes vasos mediastínicos de trayecto y calibre normal. No se observa linfonodos mediastínicos aumentados de tamaño. No se identifican lesiones óseas traumáticas ni infiltrativas.
Impresión: Pequeños nódulos pulmonares derechos, estables en tamaño en más de dos años de control, lo que otorga caracteres de benignidad.